TC de tórax

Hallazgos:
Árbol traqueo bronquial principal permeable. Moderado enfisema centrolobulillar y paraseptal difuso, sin cambios. No se observan focos de condensación. Nódulos pulmonares sin cambios significativos, por ejemplo los que se ubican en: - Segmento apical del lóbulo superior derecho, de 4 mm (imagen 75). - Segmento superior del lóbulo inferior izquierdo, de 4 mm (imagen 77). - Segmento de lateral del lóbulo medio, de 3 mm (imagen 208). - Segmento anterior del lóbulo superior derecho, paracisural, de 3 mm (imagen 148). No han aparecido nuevos nódulos. Superficies pleurales y pericardio sin alteraciones. Corazón de tamaño normal. Grandes vasos mediastínicos de trayecto y calibre normal. Ateromatosis cálcica aórtica. Vía venosa en tronco braquiocefálico izquierdo. No se observan linfonodos mediastínicos aumentado de tamaño. Cambios degenerativos en columna dorsal, con algunas imágenes escleróticas en cuerpos vertebrales, sin cambios.

Impresión diagnóstica:
Nódulos pulmonares bilaterales de naturaleza indeterminada, sin cambios. Moderado enfisema pulmonar. Ateromatosis cálcica aórtica.